TC de tórax
Hallazgos: Se logra adecuado contraste a nivel de arteria pulmonar y ramas segmentarias. Presenta artefacto por movimiento cardiaco. No se observan defectos de llene en arteria pulmonar sugerentes de trombos. Arteria pulmonar levemente aumentada de calibre, mide hasta 32 mm, sin otros signos de hipertensión pulmonar. Cámaras cardiacas de tamaño normal, sin desviación de septo y con relación VD/VI menor a 1. Árbol tráqueo-bronquial principal permeable. Atelectasia completa de lóbulo inferior derecho y parcial pero significativa del lóbulo inferior izquierdo. Grandes vasos mediastínicos de trayecto y calibre normal. Leve ateromatosis cálcica aórtica. Linfonodos mediastinitos aumentados de tamaño, miden hasta 16 mm en region subcarinal. Derrame pleural bilateral con leve atelectasia pasiva de aspecto posterior de lóbulos superiores.
Impresión: Examen negativo para tromboembolismo pulmonar. Atelectasia completa de lóbulo inferior derecho y parcial del lóbulo inferior izquierdo. Leve derrame pleural bilateral. Leve aumento de calibre de arteria pulmonar. Leve ateromatosis cálcica aórtica. Adenopatias mediatínicas.